Informe de TC de tórax

Descripción de hallazgos:
Árbol traqueobronquial principal permeable. Pulmones adecuadamente insuflados. No se observa focos de condensación pulmonar. Cicatriz pulmonar en el ápice pulmonar derecho. En relación a examen previo se observa persistencia de los quistes pulmonares descritos, así como también de las opacidades nodulares presentes en el estudio previo, sin cambios significativos respecto a éste. Vasos mediastínicos de configuración habitual. Calcificaciones parietales en la aorta. En el examen actual ni hay signos de derrame pleural Corazón de tamaño normal, sin signos de derrame pericárdico.

Impresión:
Control. Examen sin variaciones significativas respecto a estudio previo, salvo la desaparición del derrame pleural derecho.